TOMOGRAFÍA COMPUTADA DE TÓRAX

HALLAZGOS:
Árbol traqueo-bronquial principal permeable. No se observa focos de condensación. Los múltiples nódulos y opacidades pulmonares sólidos y subsólidos visibles en estudio previo no han cambiado significativamente de tamaño. A modo de ejemplo, en el segmento apical del lóbulo superior derecho hay una opacidad focal sólida de 12 mm (imagen 23), sin cambios. No han aparecido nuevos nódulos. No se observan focos de condensación. No se observa derrame pleural. Corazón de tamaño normal. No se observa derrame pericárdico. Grandes vasos mediastínicos de calibre y trayecto conservado. Ateromatosis aorto-coronaria calcificada. No se observan linfonodos hiliares o mediastínicos aumentados de tamaño. Esqueleto torácico sin evidencias de lesión ósea traumática ni destructiva.

IMPRESIÓN:
Control de nódulos pulmonares, sin cambios respecto a estudio previo. Ateromatosis aortocoronaria.